Tomografía computada de tórax

Hallazgos:
Tráquea y bronquios principales permeables. Compromiso pulmonar difuso, caracterizado por enfisema, áreas nodulares peribronquiales con algunos nódulos cavitados, y dilatación de los bronquios correspondientes en los lóbulos superiores. Se observan múltiples nódulos pulmonares bilaterales, más abundantes en las bases, y un nódulo en el lóbulo superior derecho, segmento anterior, de 14 mm adosado a la pleura mediastínica. Aorta torácica con ateromatosis más acentuada en el arco, arteria pulmonar de calibre normal. Corazón de tamaño normal. Linfonodos mediastínicos paratraqueales inferiores y subcarinales, si bien no mayores de 10 mm.

Impresión diagnóstica:
Nódulo sospechoso en el lóbulo superior derecho. Múltiples nódulos pulmonares de aspecto indeterminado. Alteración pulmonar atribuible al uso de tabaco caracterizado por elementos de enfisema e histiocitosis. Ateromatosis de la aorta torácica.